TOMOGRAFÍA COMPUTADA DE TÓRAX
HALLAZGOS: Árbol traqueo-bronquial principal permeable. No se observa focos de condensación. Pequeños nódulos pulmonares de 2 mm en el segmento anterior del LSI (imagen 82) y en el segmento posterior del LII (imagen 226), sin cambios respecto a estudio previo. Otro nódulo sólido de 4 mm en el segmento basal lateral del lóbulo inferior izquierdo (227), también sin cambios. No han aparecido nódulos ni derrame pleural. Superficies pleurales y pericardio sin alteraciones. Corazón de tamaño normal. Grandes vasos mediastínicos de calibre conservado. No se observa adenopatías mediastínicas, hiliares ni axilares. Esqueleto torácico sin lesiones traumáticas ni infiltrativas. Espondilosis dorsal.
IMPRESIÓN: Pequeños nódulos pulmonares izquierdos, sin cambios desde 2015.